TOMOGRAFÍA COMPUTADA DE TÓRAX
HALLAZGOS: Vía aérea principal permeable. Derrame pleural izquierdo moderado y derecho leve, sin signos de organización, con densidad de agua. Atelectasia parcial de los lóbulos inferiores, mayor a izquierda y del lóbulo medio. Engrosamiento septal liso bilateral. No se identifica nódulos pulmonares mayores de 5 mm. Grandes vasos mediastínicos de calibre conservado. Defectos de llene hipodensos en ramas segmentarias y subsegmentarias de la arteria pulmonar para el segmento lateral del lóbulo medio, las que se encuentran disminuidas de calibre. Arteria subclavia derecha aberrante, como variante anatómica. Extensas placas de ateroma parcialmente calcificadas aórticas y en vasos supraaórticos, de superficie ulcerada en dicha arteria subclavia aberrante. Corazón de tamaño conservado. No se observa derrame pericárdico. Linfonodos mediastínicos prevasculares, paratraqueales superiores e inferiores bilaterales, subaórticos, subcarinales y paracardíacos e hiliares bilaterales levemente aumentados de tamaño hasta 14 mm, de centro hipodenso y parcialmente calcificados. Leve enfisema de partes blandas de la pared torácica. Esqueleto torácico sin lesiones destructivas.
IMPRESIÓN DIAGNÓSTICA: Derrame pleural moderado izquierdo y leve derecho. Tromboembolismo pulmonar segmentario y subsegmentario del lóbulo medio, sin signos de sobrecarga ventricular derecha. Adenopatías hiliares y mediastínicas. Algunos signos de congestión pulmonar. Ateromatosis aórtica y de troncos supraaórticos.